Informe de TC de tórax

Descripción de hallazgos:
Arbol tráqueo bronquial principal permeable. Grandes vasos mediastínicos de calibre y trayecto normal. Pulmones adecuadamente insuflados sin imágenes de condensación. Nódulo de 3 mm. calcificado en el segmento apical del lóbulo superior derecho. No se observa linfonodos mediastínicos aumentados de tamaño. No se observa derrame pleural ni neumotórax. Corazón de tamaño normal. No se observa derrame pericárdico. Pequeño nódulo tiroídeo derecho.

Impresión:
Sin hallazgos significativos. Pequeño nódulo tiroídeo.